Tomografía computada de tórax

Hallazgos:
Examen limitado por artefactos de movimiento. Se obtuvo buena representación del tronco y las ramas de la arteria pulmonar. No se observan defectos de llenado sugerentes de trombos. Calibre del tronco de la arteria pulmonar alcanza 2,9 cm. La relación entre el diámetro del ventrículo derecho y el ventrículo izquierdo es igual a 1. No se observa derrame pericárdico ni derrame pleural. A nivel del parénquima pulmonar no observo focos de condensación. En cortes abdominales bajos se observan dos formaciones hepaticas hipodensas.

Impresión diagnóstica:
Examen sin evidencias de TEP.